Informe de TC de tórax

Descripción de hallazgos:
Adecuada opacificación de la arteria pulmonar y de sus ramas principales, no identificando defectos de llene sugerentes de tromboembolismo pulmonar. Corazón de tamaño conservado. Calcificaciones coronarias. Dilatación del tronco de la arteria pulmonar, que a nivel de su bifurcación mide hasta 33 mm. Tubo traqueal a 29 mm de la carina. Algunas secreciones distales al tubo y en bronquios fuentes. Pulmones menor insuflados. Aumento de la densidad de las opacidades pulmonares periféricas bilaterales conocidas y del engrosamiento de los septos asociado, conservando similar a extensión. En este control se han configurado focos de condensación, más evidentes en segmento apicoposterior del LSI y en ambos lóbulos inferiores. Condensación - atelectasia prácticamente completa del lóbulo inferior izquierdo, con contenido en lumen bronquial de la rama lobar y de algunos de sus segmentos basales. También algunos de los segmentos basales del lóbulo inferior derecho presentan contenido endoluminal. Aorta torácica ascendente dilatada, mide 45 mm de diámetro, con tenues calcificaciones en el arco. Se ha agregado mínimo derrame pleural bilateral. Pericardio sin cambios. Adenopatías hiliares derechas de hasta 10 mm, posiblemente reactivas. Sonda enteral con extremo distal infradiafragmático. Vía venosa yugular derecha e izquierda con extremos distales en vena cava superior e innominada respectivamente. Ha aparecido leve cantidad de líquido libre hacia el polo superior del bazo.

Impresión diagnóstica:
Estudio sin hallazgos sugerentes de tromboembolismo pulmonar. Control de neumonía covid 19, con incremento en densidad de las opacidades pulmonares bilaterales, predominando actualmente las áreas de condensación hacia los lóbulos inferiores. Imagen sugerente de contenido mucoso en rama lobar inferior izquierda. Dilatación del tronco de la arteria pulmonar. Mínimo derrame pleural bilateral. Líquido libre periesplénico. Resto sin cambios.